Tomografía computada de tórax

Hallazgos:
Examen con opacificación de la arteria pulmonar y ramas centrales. Flujo enlentecido hacia las ramas segmentarias y subsegmentarias de los lóbulos inferiores. En estas condiciones, no se identifica imágenes categóricas de tromboembolismo pulmonar. Tronco de la arteria pulmonar de 33mm de diámetro. Pequeñas placas de ateromatosas calcificadas en raíz aórtica, arco y porción descendente de la aorta, en arteria subclavia izquierda y en tronco braquiocefálico. Corazón aumentado de tamaño con relación VD/VI < 1. Stent en tronco izquierdo y segmento proximal de arteria circunfleja. Calcificaciones en arterias coronarias. Pequeñas adenopatías mediastínicas prevasculares de hasta 9 mm. Pericardio sin alteraciones. Derrame pleural bilateral de moderada cuantía, asociado a atelectasia parcial de los lóbulos inferiores. Árbol traqueo-bronquial principal permeable. Engrosamiento bronquial difuso. Pulmones hipoinsuflados, sin imágenes de condensación ni nódulos sospechosos. Opacidad en vidrio esmerilado difuso, engrosamiento septal y del intersticio axial bilateral. Esqueleto torácico sin lesiones traumáticas ni infiltrativas evidentes. Marcapasos unicameral, con catéter continuo con extremo distal en VD. Hernia hiatal por deslizamiento, con fondo gástrico ascendido al tórax.

Impresión:
Sin evidencias de tromboembolismo pulmonar. Signos de hipertensión pulmonar. Ateromatosis aorto-coronaria y de vasos supraaórticos. Moderado derrame pleural bilateral. Signos de congestión pulmonar. Cardiomegalia. Hernia hiatal.